TC DE TÓRAX

DESCRIPCIÓN DE HALLAZGOS:
Árbol tráqueo bronquial principal permeable. La aorta ascendente mide 39 mm y la descendente 33 mm. El tronco de la pulmonar mide 23 mm. Placas de ateromatosis cálcica en arco aórtico. A nivel de algunas ramas de la arteria pulmones en el lóbulo inferior derecho se observa imágenes hipodensas intra luminales. Pequeño foco de condensación en el segmento posterior del LII. Nódulos centrolobulillares y áreas en “árbol en brote” en el lóbulo superior derecho y ambos lóbulos inferiores. Bandas atelectásicas subsegmentarias de ambos lóbulos inferiores. Linfonodo subcarinal levemente aumentado de tamaño No se observan otros linfonodos mediastínicos aumentados de tamaño. No se observa derrame pleural ni neumotórax. Corazón de tamaño normal. No se observa derrame pericárdico. Espondilosis dorsal asociado a escoliosis.

IMPRESIÓN DIAGNÓSTICA:
Foco de condensación en el lóbulo inferior izquierdo y signos de bronquiolitis infecciosa. Bandas atelectásicas subsegmentarias basales bilaterales. Imágenes intraluminales hipodensas en ramas segmentarias basales derechas de la arteria pulmonar que podrían corresponder a émbolos.